Informe de TC de tórax

Hallazgos:
Tráquea y bronquios de calibre normal. Cambios postquirúrgicos del lóbulo inferior derecho y lóbulo medio. Adyacente al área quirúrgica del lóbulo inferior derecho persiste nódulo de 10 mm que no ha variado de tamaño respecto del control previo. Se observa una segunda lesión nodular adyacente al lecho quirúrgico inmediatamente caudal, de 9 mm en la actualidad, que no ha variado de tamaño respecto del control previo. No se han agregado lesiones nodulares pulmonares. Gruesa banda parenquimatosa de 5 mm de espesor del aspecto lateral del lóbulo medio, que no ha variado respecto del control previo. Múltiples bandas retractiles pulmonares derechas cicatriciales, sin variación. No hay evidencia de derrame pleural. Corazón de tamaño normal. Arteria pulmonar de calibre conservado. Aorta de calibre normal, levemente elongada, con placas de ateroma calcificada las paredes. Vena cava superior y tronco vasculares supraaórticos calibres conservados. Catéter de quimioterapia con extremo izquierdo. No se han agregado adenopatías mediastínicas ni axilares. Nódulo tiroideo derecho de 11 mm hipodensa, sin cambios. Secuelas de fracturas consolidadas del sexto y séptimo arco costal derechos. Cambios degenerativos de la columna dorsal. Discreta hernia del hiato por deslizamiento.

Impresión:
Control de Ca de colon operado y metastasectomía pulmonar derecha. Nódulos en lóbulo inferior derecho adyacentes al lecho quirúrgico, estables. No hay variaciones significativas respecto del control previo del 2 de abril del 2018.